TC DE TÓRAX

HALLAZGOS:
Traquea y bronquios principales permeables. No se observa focos de condensación. En el lóbulo medio se identifica dos nódulos de 3,5 y 4 mm. Nódulo subpleural de 4 mm. en el segmento basal lateral del lóbulo inferior derecho. Nódulo de 4,5 mm. en el segmento basal ántero medial del lóbulo inferior izquierdo. Los nódulos descritos no muestran variaciones de tamaño respecto a examen previo. No se identifica derrame pleural. Superficies pleurales lisas. Linfonodos mediastínicos de tamaño normal. Grandes vasos mediastínicos de calibre y trayecto conservados. Corazón de tamaño normal. Reservorio de quimioterapia con catéter subclavio izquierdo, con extremo distal insinuado en vena cava superior.

IMPRESIÓN DIAGNÓSTICA:
Nódulos pulmonares bilaterales sin cambios.